TC de tórax

Descripción de hallazgos:
Examen técnicamente adecuado, con buena opacificación de la arteria pulmonar y sus ramas. No se observan defectos de llene en el árbol arterial pulmonar compatibles con trombos. Tronco de la arteria pulmonar de 27 mm de diámetro. Corazón de tamaño normal. Aorta torácica permeable y de calibre normal. Adenopatías paratraqueal superior derecha de 11 mm y supraclaviculares derechas de 14 mm. Linfonodos mediastinicos parcialmente calcificados. No se observa derrame pericárdico. Líquido pleural laminar izquierdo. Árbol traqueo-bronquial principal permeable. En ambos campos pulmonares se observan condensaciones de márgenes mal definidos y opacidades en vidrio esmerilado parcheadas, en todos los lóbulos, de predominio periférico y en las bases, varias de morfología en banda, con fino respecto subpleural, a modo de neumonía organizada. Esqueleto torácico sin evidencia de lesiones traumáticas ni destructivas.

Impresión diagnóstica:
Examen sin evidencias de tromboembolismo pulmonar. Neumonía multifocal bilateral, con hallazgos típicamente reportados en COVID 19. Adenopatías mediastínica y supraclaviculares derechas.